Tomografía computada de tórax
Hallazgos: Examen con buena opacificación de la arteria pulmonar y sus ramas. No se observa defectos de llene en el árbol arterial pulmonar compatibles con trombos. Tronco de la arteria pulmonar de 26 mm de diámetro. Aorta de trayecto y calibre normal. Cámaras cardiacas de tamaño conservado, con relación VD/VI < 1. Leve derrame pericárdico, de significativa menor cuantía con respecto a examen previo. Calcificaciones coronarias. Tronco venoso braquiocefálico no visible, con extenso desarrollo de circulación colateral venosa en la pared torácica izquierda. Venas subclavias y vena cava superior permeables. Catéter venoso subclavio derecho con extremo distal en vena cava superior. Persiste tejido con densidad de partes blandas en mediastino anterior, mal delimitado y que muestra realce con el uso de contraste, sin cambios significativos. En particular no han aparecido colecciones ni neumomediastino. Adenopatías mediastínicas y retroperitoneales, sin cambios. Leve derrame pleural izquierdo. Ya no se observa derrame a derecha. Tráquea y bronquios principales permeables. Traqueostomía bien posicionada. Esqueleto torácico sin lesiones de aspecto agresivo. Alambres de esternotomía continuos. Sonda enteral avanzada en estomago.
Impresión: Examen sin evidencias de tromboembolismo pulmonar. Tejido de partes blandas en mediastino anterior de aspecto neoplasico, sin cambios significativos. Signos de trombosis crónica del tronco venoso braquiocefálico izquierdo. Leve derrame pericardico, de significativa menor cuantía. Leve derrame pleural izquierdo. Resto sin variaciones significativas.